TC DE TÓRAX

DESCRIPCIÓN DE HALLAZGOS:
Catéter con reservorio con extremo ubicado en aurícula derecha. Tráquea y bronquios permeables. No se observan focos de condensación o nódulos sospechosos. No se observa derrame pleural. Aorta torácica y arteria pulmonar de calibre conservado. Vía venosa con extremo en vena cava superior. Corazón de tamaño normal. No se observan adenopatías hiliares o mediastínicas. Estructura ósea sin lesiones destructivas o infiltrativas.

IMPRESIÓN DIAGNÓSTICA:
Examen sin hallazgos sugerentes diseminación en el tórax.